Tomografía computada de tórax

Hallazgos:
Arbol traqueobronquial principal permeable. La masa del lóbulo inferior izquierdo descrita en el estudio previo ha disminuido significativamente de tamaño, en el examen previo medía 6,8 cm y en el examen actual 5,5 cm. Persisten múltiples nódulos pulmonares bilaterales, si bien la mayoría ha disminuido de tamaño, a modo de ejemplo aquel nódulo sólido presente en el segmento basal lateral del lóbulo inferior derecho en el examen previo medía 10,6 mm y en el actual 8,2 mm, y se encuentra cavitado, dos nódulos del segmento basal posterior del lóbulo inferior izquierdo que medían 10 y 9 mm., actualmente miden 7 y 6 mm respectivamente, un nódulo presente en el segmento anterior del lóbulo superior izquierdo en el examen previo era sólido y medía 11 mm y en el examen actual se encuentra cavitado y mide 8 mm, el resto de los nódulos visibles en ambos campos, la mayoría de éstos se encuentra cavitado en la actualidad, no observando aparición de nuevos nódulos pulmonares. En cuanto a la masa de adenopatías subcarinal que era evidente en estudio previo actualmente persiste de similares características. Se aprecia una mínima lámina de líquido pleural en el seno costofrénico izquierdo. Aorta y arteria pulmonar permeables y de calibre normal. Corazón de tamaño normal. No hay alteraciones pericárdicas.

Impresión diagnóstica:
Control de Ca pulmonar, con disminución significativa del volumen de la masa primaria y de los múltiples nódulos pulmonares con respecto al estudio previo.